TC DE TÓRAX
HALLAZGOS: Corazón y grandes vasos mediastínicos de calibre y trayecto normal. No observo adenopatías mediastínicas. Tráquea y bronquios principales permeables. Opacidades alargadas, asociadas a bandas parenquimatosas retractiles en el vértice izquierdo, parcialmente calcificada, de aspecto residual, las cuales no han variado en forma significativa. Opacidades de relleno alveolar parcial en lóbulo inferior derecho, en áreas previamente no comprometidas, cabe consignar que las zonas de consolidación visibles en estudio previo, ya no son visibles. No observo evidencias de fibrosis pulmonar.
IMPRESIÓN: Sin evidencias de diseminación torácica. Patrón de relleno alveolar migratorio con menor compromiso respecto a estudio previo.